Hallazgos:
Árbol tráqueo-bronquial principal permeable. Pulmones adecuadamente insuflados, sin imágenes de condensación. Nódulos pulmonares cisurales izquierdos, sugerentes de linfonodos. La superficie pleural y pericardica sin alteración. Corazón de tamaño normal. Grandes vasos mediastínicos de trayecto y calibre conservado. El tronco de la arteria pulmonar mide 28 mm. No se observan Linfonodos mediastínicos aumentados de tamaño. Esqueleto torácico sin lesiones traumáticas ni infiltrativas evidentes. Espondilosis dorsal. Hígado de forma y tamaño conservado, con disminución de la densidad en forma difusa.

Impresión:
TC de tórax sin hallazgos de significado patológico. Esteatosis hepática.